Descripción de hallazgos: Adecuada opacificación de la arteria pulmonar y de sus ramas principales, identificando defectos de llene y dilatación en arterias para el segmento anterior del LSD con extensión a algunas de sus ramas subsegmentarias y también para ramas subsegmentarias de los segmentos basales posterior y medial del LID. Corazón de tamaño normal, con relación VD /VI menor de 1. Tronco de la arteria pulmonar de calibre normal, mide 29 mm. Resto de los grandes vasos mediastínicos de calibre normal. Finas calcificaciones parietales en el arco aórtico Superficies pleurales y pericardio sin alteraciones. Vía aérea central principal permeable con escasas secreciones. Pulmones poco insuflados. Focos de condensación y algunas opacidades en vidrio esmerilado en todos los lóbulos pulmonares, de predominio periférico en el aspecto posterior de ambos campos pulmonares y algo mayor hacia las bases. Se asocia leve engrosamiento de los septos hacia las bases. Algunos linfonodos hiliares bilaterales de hasta 9mm. Esqueleto torácico sin lesiones agresivas evidentes. Cambios degenerativos dorsales. Aumento difuso de la glándula tiroides.
Impresión: Tromboembolismo pulmonar de ramas segmentarias y subsegmentarias del pulmón derecho de aspecto agudo y sin signos de sobrecarga del VD. Hallazgos en parénquima pulmonar compatibles con diagnóstico de neumonía Covid 19. Bocio.